HALLAZGOS:
Vía aérea principal permeable. No se observa focos de condensación ni nódulos pulmonares mayores de 4 mm. Atelectasias subsegmentarias basales izquierdas. No se observa derrame pleural. Grandes vasos mediastínicos permeables y de calibre conservado. Corazón de tamaño normal. Placas de ateroma coronarias. Linfonodos mediastínicos de tamaño normal. Esqueleto torácico sin lesiones destructivas.

IMPRESIÓN:
Sin evidencia de diseminación secundaria. Ateromatosis coronaria.